Tomografía computada de tórax
Hallazgos: Tráquea y bronquios de calibre normal. No se observa focos de condensación. Bandas atelectásicas bibasales. No se han agregado lesiones nodulares pulmonares. No hay evidencias de derrame pleural. Corazón de tamaño normal. Arteria pulmonar de calibre conservado. Aorta de calibre normal, con placas de ateroma calcificadas en las paredes. Glándula tiroides aumentada de tamaño, con nódulo calcificado a derecha. Persiste masa mamaria izquierda irregular asociada a engrosamiento del plano cutáneo de 43 mm, sin variación significativa. Lesión retráctil en la unión de cuadrantes externos de la mama izquierda, de aspecto postquirúrgico. Importante engrosamiento del plano cutáneo y edema del tejido adiposo mamario derecho ya visible en estudio previo. Adenopatías axilares bilaterales de hasta 17 mm a derecha y de 10 mm a izquierda, midiendo previamente 11 mm y 7 mm, respectivamente. No se observa adenopatías mediastínicas. Extenso compromiso blástico en cuerpos vertebrales y arcos costales, que no han variado respecto del control tomográfico previo. Secuela de fractura del tercio lateral de la clavícula derecha. Nódulos sólidos el plano dermo-epidérmico de la pared tórax, algunos de menor tamaño y otros estables.
Impresión: Leve incremento de tamaño de las adenopatías axilares bilaterales. Resto sin variación.